Descripción de hallazgos: Examen técnicamente suficiente, con buena opacificación de la arteria pulmonar y sus ramas principales, con menor contraste en ramas subsegmentarias bibasales. No se observan defectos de llene categóricos en el árbol arterial pulmonar compatibles con trombos. Tronco de la arteria pulmonar de 22 mm de diámetro. Cámaras cardiacas de tamaño conservado, con relación VD/VI < 1. No se observa derrame pericárdico. Grandes vasos mediastínicos de trayecto calibre habitual. Mínima ateromatosis calcificada de vasos supraaórticos y aorta. Adenopatías paratraqueales superiores, inferiores e hiliar derechas de hasta 14 mm. Superficies pleurales sin alteraciones. Árbol traqueo-bronquial principal permeable. Múltiples focos de condensación de distribución predominantemente periférica bilaterales, que comprometen todos los lóbulos pulmonares, con mayor compromiso de los aspectos posteriores de ambos lóbulos inferiores. Estructuras óseas sin lesiones de aspecto agresivo.
Impresión: Examen sin evidencias categóricas de tromboembolismo pulmonar. Neumonía multifocal, con hallazgos altamente sugerentes de neumonía por COVID 19. Adenopatías mediastínicas e hiliar derecha.